Hallazgos: Vía aérea principal permeable. No se observa condensaciones. Estabilidad en número y tamaño de los pequeños nódulos pulmonares bilaterales. Superficie pleural lisa, sin derrame. Grandes vasos mediastínicos permeables y de calibre conservado. Placas de ateroma parcialmente calcificadas aórticas. Reservorio de quimioterapia en región pectoral derecha, con extremo de catéter en vena cava superior. Corazón de tamaño normal, no se observa derrame pericárdico. Linfonodos mediastínicos normales. Sin lesiones óseas de aspecto agresivo.
Impresión: Nódulos pulmonares, estables. Ateromatosis aórtica.